TC de tórax
Hallazgos: Vía aérea principal permeable. Moderado derrame pleural derecho. Condensación y atelectasia que compromete gran parte del lóbulo inferior derecho y atelectasia segmentaria basal posterior izquierda. No se observa neumotórax. Grandes vasos mediastínicos de calibre conservado. Pequeño defecto de llene hipodenso en el lumen de la vena yugular interna derecha. Corazón de tamaño normal. Linfonodo paratraqueal superior derecho de 10 mm.
Impresión: Moderado derrame pleural derecho. Condensación y atelectasia derecha asociada al derrame. Atelectasia segmentaria basal izquierda. Trombosis parcial de vena yugular interna derecha.